Hallazgos:
Árbol tráqueo bronquial de calibre normal, con algunas secreciones traqueales. Pulmones hiperinsuflados, presenta enfisema centrolobulillar y paraseptal de predominio superior. No se observa imágenes de condensación ni nódulos sospechosos. Superficies pleurales y pericardio sin alteraciones. Corazón de tamaño normal. Ateromatosis coronaria. Ateromatosis aórtica marginal. No se observan linfonodos mediastínicos aumentados de tamaño. Esqueleto torácico sin lesiones destructivas. Algunos signos de espondilosis dorsal. Tiroides aumentada de tamaño a expensas de lóbulo derecho, mide aproximadamente 43 x 35 x 46 mm en su eje axial, anteroposterior y cefalocaudal. Presenta contextura heterogénea con al menos dos nódulos visibles, hipodensos, de 25 y 15 mm respectivamente asociado a desviación de la tráquea y extensión caudal de menos del 50%, levemente por debajo del manubrio esternal hacia el mediastino.

Impresión diagnóstica:
Enfisema pulmonar. Bocio nodular cervical con extensión torácica.